TOMOGRAFÍA COMPUTADA DE TÓRAX
HALLAZGOS: Árbol traqueobronquial principal permeable. No se observa focos de condensación. Algunas bandas atelectásicas de predominio en segmentos basales posteriores. No se observa derrame pleural ni neumotórax. Superficies pleurales y pericardio sin alteraciones. Corazón de tamaño conservado. Grandes vasos mediastínicos de trayecto y calibre conservados. No se observa linfonodos mediastínicos aumentados de tamaño. Fractura del primer cartílago costal derecho, a aproximadamente 6 mm de la superficie articular esternal, con desplazamiento completo hacia posterior del fragmento lateral de cartílago. Esto se asocia a leve cantidad de líquido hiperdenso en el mediastino anterior y a aumento de volumen y densidad de las partes blandas adyacentes. Pequeño cuerpo óseo corticado adyacente a la articulación acromioclavicular derecha, de aspecto antiguo.
IMPRESIÓN DIAGNÓSTICA: Fractura desplazada del primer cartílago costal derecho, asociada hematoma mediastínico anterior.